Hallazgos:
Árbol tráqueo-bronquial principal permeable. Bronquiectasias cilíndricas y atelectasia cicatricial del segmento posterior del lóbulo superior derecho. Las bronquiectasias y bronquiolectasias por tracción bilaterales de distribución central y periférica, de predominio en segmentos anteriores de lóbulos superiores y el segmento superior del lóbulo inferior derecho persisten sin cambios. Los engrosamientos pleurales focales, algunos de ellos con calcificaciones, no presentan variaciones. Pulmones sin imágenes de condensación ni nódulos sospechosos, en particular, los focos de relleno alveolar y vidrio esmerilado del lóbulo superior izquierdo y segmento posterior del lóbulo superior derecho han desaparecido. No se observa derrame pleural. Corazón de tamaño normal. Calcificación del anillo mitral. No se observa derrame pericárdico. Vasos mediastínicos de trayecto y calibre normal. Calcificaciones parietales aórticas, del tronco braquiocefálico derecho, la arteria subclavia izquierda y arterias coronarias, similares a estudio previo. El tronco de la arteria pulmonar mide 28 mm. No se observa adenopatías mediastínicas. Algunos linfonodos mediastínicos e hiliares derechos calcificados. Vesícula biliar con calcificación difusa de su pared y cálculos calcificados en el lumen. Discopatías multisegmentarias dorsales. Disminución de altura de los cuerpos vertebrales T8 y T11.

Impresión diagnóstica:
Enfermedad pulmonar intersticial fibrosa con patrón inconsistente con UIP, estable. Aterosclerosis aortocoronaria y de vasos supraórticos. Vesícula en porcelana y colelitiasis.